TC de tórax

Hallazgos:
Árbol traqueo-bronquial principal permeable. Extenso foco de condensación que compromete casi completamente el LSD, asociado a numerosas cavidades comunicadas algunas de ella presentan niveles .Hay compromiso del segmento superior del LID.Engrosamiento de paredes bronquiales, septos engrosados, zonas de atenuación en vidrio esmerilado y presencia de nodulillos centrolubulillares, algunos con distribución en árbol en brote en lóbulo medio y LSD. No hay derrame pleural ni pericárdico, tampoco neumotorax Corazón de tamaño normal. Grandes vasos mediastínicos de trayecto y calibre normales. Aorta ascendente mide 32 mm, aorta descendente 21mm y tronco de la arteria pulmonar 20 mm Adenopatías paratraqueal inferior, subcarinales, hilares derechas la mayor de 12 mm. No presenta paredes hipercaptantes ni centro hipodensos

Impresión diagnóstica:
Extensa condensación en pulmón derecho, con cavitaciones, posiblemente secundario a TBC.Signos de broquilitis en LSD y LM.Adenopatias mediastinicas